TC de tórax

Descripción de hallazgos:
Árbol traqueo-bronquial principal permeable. No se observa imágenes de condensación ni nódulos sospechosos. Patrón de retículo subpleural bilateral, mayor hacia las bases pulmonares, asociado a bronquiectasias por tracción, sin apreciarse un panal categórico. Áreas de vidrio esmerilado parcheadas, mayor en las bases pulmonares, que impresiona en relación a las zonas de fibrosis. No se identifica derrame pleural ni pericárdico. Corazón de tamaño normal. Tronco de la arteria pulmonar aumentada de calibre, mide 34 mm. Resto los grandes vasos mediastínicos son de trayecto y calibre normales. Se observan algunos linfonodos mediastínicos calcificados, el mayor de 10 mm de diámetro. Esqueleto torácico sin lesiones traumáticas ni destructivas. Cambio degenerativo de columna dorsal.

Impresión:
Enfermedad pulmonar difusa, con elementos de fibrosis y patrón radiológico de posible UIP. Dilatación de la arteria pulmonar, posiblemente en contexto de hipertensión pulmonar.